Informe de TC de tórax

Descripción de hallazgos:
Artefacto de movimiento en bases que limita la evaluación del examen. Tráquea y bronquios principales permeables. Condensación en el segmento basal posterior izquierdo, rodeado por tenue halo de vidrio esmerilado. Nódulo pulmonar de 14 mm basal posterior derecho, de naturaleza indeterminada. No se observa derrame pleural. Corazón de tamaño normal. Pequeña cantidad de líquido pericárdico. Grandes vasos mediastínicos de trayecto calibre normal. Como variante se identifica vena hemiácigos accesoria. No se aprecian linfonodos mediastínicos aumentado de tamaño. Esqueleto torácico sin lesiones traumáticas ni destructivas evidentes. Hernia de Bochdalek izquierda y eventración del diafragma a nivel de la apófisis xifoides, patrón de los cuales protruye tejido adiposo, sin evidencia de complicaciones.

Impresión:
Condensación del lóbulo inferior izquierdo, compatible con proceso inflamatorio - Infeccioso. Nódulo pulmonar derecho de naturaleza indeterminada. Hernia de Bochdalek no complicada.